TOMOGRAFÍA COMPUTADA DE TÓRAX
ANTECEDENTES CLÍNICOS: Neoplasia recto. Etapificación.
DESCRIPCIÓN DE HALLAZGOS: Tráquea y bronquios permeables. Leve engrosamiento paredes bronquiales. Parénquima pulmonar sin focos de condensación. Banda atelectásica basal izquierda. Numerosos nódulos pulmonares bilaterales, a derecha, mayor de ellos en el lóbulo inferior de 10 mm (imagen 227). En el lado izquierdo una opacidad nodular adyacente al mediastino, de contorno irregular de 17 mm. Pequeños nódulos en relación a la cisura menor. Derrame pleural marginal bilateral. Aorta torácica y arteria pulmonar de calibre conservado. Corazón de tamaño normal. No se observan adenopatías hiliares o mediastínicas. Linfonodos cervicales inferiores y axilares normales. Estructura ósea sin lesiones destructivas o infiltrativas.
IMPRESIÓN: Nódulos pulmonares bilaterales y nódulos pleurales derechos sospechosos de lesiones secundarias. Mínimo derrame pleural bilateral.